TC DE TÓRAX
HALLAZGOS: Examen técnicamente limitado por hipoinsuflación y artefactos de movimiento. Árbol tráqueo-bronquial principal permeable. Opacidades en vidrio esmerilado difusas posiblemente en contexto de hipoinsuflación. Discreto engrosamiento del intersticio pulmonar, que puede estar en contexto de edema. Derrame pleural bilateral de moderada cuantía y baja densidad. Derrame pericárdico de moderada cuantía y baja densidad. Linfonodos mediastínicos prominentes. Linfonodos subcarinal de 14 mm e hiliar derecho de 10 mm. Grandes vasos mediastínicos de trayecto y calibre normal. Corazón de tamaño normal. Edema en el plano celular subcutáneo.
IMPRESIÓN: Examen técnicamente limitado. Discreto engrosamiento del intersticio pulmonar, podría estar en contexto de edema. Opacidades en vidrio esmerilado difusas posiblemente en contexto de hipoinsuflación. Algunas densidades focales podrían estar en contexto de ocupación alveolar. Controlar. Derrame pleural de moderada cuantía bilateral. Derrame pericardico de moderada cuantía bilateral. Adenopatías mediastínicas e hiliares.